TOMOGRAFÍA COMPUTADA DE TÓRAX
DESCRIPCIÓN DE HALLAZGOS: Adecuado contraste de arteria pulmonar. Dilatación y extensos defectos de llene que comprometen las arterias pulmonares principales, extendiéndose a las ramas lobares y segmentarias y subsegmentarias, especialmente en lóbulos inferiores. Tronco de la arteria pulmonar mide 28 mm. Aumento de tamaño de las cámaras cardíacas derechas, con una relación VD - VI mayor de 1. Imágenes hipodensas entre las trabécula del VD, que pudieran corresponder a trombos intracavitarios. No se observa derrame pericárdico. Aorta torácica de calibre conservado, con algunas placa de ateroma mixtas parietales. Linfonodos mediastínicos de tamaño normal. Pequeña hernia hiatal por deslizamiento. Leve derrame pleural izquierdo. Vía aérea principal permeable. Atelectasia parcial en LII. Patrón de atenuación en mosaico pulmonar bilateral, más acentuado a derecha. Nódulo pulmonar en el segmento apical de LSD de 4 mm. Esqueleto sin lesiones destructivas.
IMPRESIÓN: Extenso tromboembolismo pulmonar bilateral de aspecto agudo, con signos de sobrecarga ventricular derecha. Leve derrame pleural izquierdo. Ateromatosis aórtica.